Informe de TC de tórax
Hallazgos: Vía aérea principal permeable. Nódulos sólidos bilaterales, los de mayor tamaño en el segmento anterior del LSI de 12 mm (imagen 113) y medial del LM de 10 mm (imagen 146). Nódulos en vidrio esmerilado de 11 mm en el segmento basal anterior del LID (imagen 141) y de 6 mm en el segmento anteromedial del LII (imagen 171). No se identifica imágenes de condensación. No se observa derrame pleural ni pericárdico. Corazón de tamaño normal. Ateromatosis coronaria. Grandes vasos mediastínicos permeables, de trayecto y calibre normales. Ateromatosis aórtica y de vasos supraaórticos. El tronco de la arteria pulmonar mide 21 mm. Múltiples adenopatías bilaterales de cadenas yugulares, supraclaviculares, axilares, mediastínicas y retrocrurales, homogénea, de contornos bien delimitados y sin calcificaciones, las de mayor tamaño en las regiones axilares de hasta 21 mm en el eje mayor. Fractura de la novena costilla derecha con signos reparativos. Lesiones óseas escleróticas y algunas líticas en cuerpos vertebrales dorsales
Impresión: Adenopatías cervicales, mediastínicas y axilares sugerentes de trastorno linfoproliferativo, asociado a múltiples lesiones vertebrales, de aspecto secundario. Nódulos pulmonares sólidos y subsólidos bilaterales, indeterminados. Ateromatosis aortocoronaria y de vasos supraaórticos.